TC de tórax
Descripción de hallazgos: Vía aérea principal permeable. Bronquiectasia cilíndrica focal en el segmento apical del lóbulo superior derecho. Extensos focos de condensación que comprometen casi la totalidad del lóbulo medio y lóbulo inferior derecho en los segmentos superior y basales posterior y lateral del lóbulo inferior derecho. Otros pequeños focos de relleno alveolar en el lóbulo inferior izquierdo. No se observa derrame pleural ni pericárdico. Grandes vasos mediastínicos de calibre normal. Linfonodos mediastínicos menores de 10 mm. Corazón de tamaño normal. Sin lesiones óseas de carácter destructivo.
Impresión diagnóstica: Neumonía multifocal, con mayor compromiso a derecha.